Hallazgos: Tráquea y bronquios permeables. Pulmones hipoinsuflados. Moderado derrame pleural derecho. Condensación atelectásica del lóbulo inferior derecho y parte del lóbulo medio. Leve derrame pleural izquierdo. Corazón aumentado de tamaño. Moderado derrame pericárdico. Grandes vasos de trayecto y calibre conservado. Linfonodos hiliares y mediastínicos normales.
Impresión diagnóstica: Derrame pleural bilateral mayor a derecha. Condensación atelectásica del lóbulo inferior y el lóbulo medio. Moderado derrame pericárdico.